HALLAZGOS:
Tráquea y bronquios principales permeables. Pulmones adecuadamente insuflados, no observo nódulos o masas pulmonares. Opacidades de aspecto residual en ambos vértices. Escasas opacidades reticulares periféricas en LSI, probablemente reflejan compromiso inflamatorio de la vía aérea pequeña. Esófago torácico difusamente dilatado, con contenido alimentario en su interior. No se demostró adenopatías mediastínicas. Corazón y vasos mediastínicos de calibre y trayecto normal, ateroma de la aorta torácica con placas de superficie irregular.

IMPRESIÓN:
Sin evidencia de diseminación torácica. Foco de bronquiolitis del LSI. Dilatación difusa del esófago torácico.